TC de tórax
Hallazgos: Arbol tráqueo bronquial principal permeable. Múltiples nódulos pulmonares bilaterales distribuidos al azar, el mayor de ellos de 29 mm. en el segmento superior del lóbulo inferior izquierdo, que se asocia a extensas áreas de ocupación del espacio aéreo con aspecto de metástasis. Leve derrame pleural izquierdo. No hay signos de neumotórax. Corazón de tamaño normal. Aorta y vena cava superior permeables, de calibre normal. En el mediastino prevascular se observa una lesión alargada con densidad de partes blandas que dada su morfología pudiera corresponder a una lesión del timo ¿hiperplasia? Ateromatosis cálcica aórtica y de arterias coronarias. No se observa derrame pericárdico. Pequeña hernia diafragmática posterior derecha con contenido adiposo.
Impresión: Extenso compromiso pulmonar metastático.